INFORME DE TC DE TÓRAX

HALLAZGOS:
Árbol traqueo-bronquial principal permeable. Leve engrosamiento de las paredes bronquiales. Secreciones en bronquio fuente derecho. Leve enfisema centrolobulillar y paraseptal. Atelectasia parcial del lóbulo medio, asociado a bronquiectasias, de aspecto cicatricial, sin cambios y atelectasias subsegmentarias en lóbulos inferiores, língula y lóbulo medio. Los focos de condensación ya no son evidentes en este control. Han aparecido nódulos centrolobulillares, algunos con configuración de árbol en brote en el segmento medial del lóbulo medio. Corazón de tamaño normal. Calcificación valvular aórtica. Superficies pleurales y pericardio sin alteraciones. Grande vasos mediastínicos de trayecto y calibre normales, permeables. Leve ateromatosis cálcica aórtica. No se observan linfonodos mediastínicos aumentados de tamaño. Reservorio de quimioterapia en el plano de la pared torácica superior izquierda, con catéter con extremo distal en vena innominada. Disminución de altura de la plataforma vertebral superior de L1, compatible con fractura por aplastamiento, sin cambios.

IMPRESIÓN:
Examen sin hallazgos sugerentes de diseminación en el tórax. Signos de bronquiolitis infecciosa en el lóbulo medio. Leve enfisema pulmonar. Atelectasia parcial del lóbulo medio ciatricial, sin cambios significativos Ateromatosis cálcica aórtica. Fractura por aplastamiento del cuerpo L1.